TC DE TÓRAX

HALLAZGOS:
Tráquea y bronquios principales permeables. No se observa imágenes de condensación ni nódulos pulmonares sospechosos. No se observa derrame pleural. Pericardio sin alteraciones. Corazón de tamaño normal. Grandes vasos mediastínicos de trayecto y calibre normales. Mínima ateromatosis cálcica aórtica. No se observan linfonodos mediastínicos aumentados de tamaño. No se observa lesiones óseas destructivas. Se ha retirado el reservorio de quimioterapia. El fragmento de catéter interrumpido ha migrado a arteria pulmonar derecha, alcanzando su extremo distal la rama segmentaria lateral para el lóbulo medio.

IMPRESIÓN:
Control de seminoma derecho operado sin evidencias de diseminación intratorácica. Fragmento de catéter en rama derecha de la arteria pulmonar Ateromatosis aórtica.